Informe de TC de tórax

Hallazgos:
Aorta torácica permeable, de calibre normal, elongada, con algunas placas calcificadas en su pared. No se observan imágenes de disección. Los vasos supraaórticos se encuentran permeables y son de características tomográficas conservadas. La arteria pulmonar alcanza una adecuada opacificación, se observa dilatada (calibre de 3.2 cm). No se observan defectos de llene a nivel del tronco ni de sus ramas segmentarias. No se observa linfonodos mediastínicos aumentados de tamaño. Silueta cardíaca levemente aumentada de tamaño. Árbol traqueobronquial principal permeable. Se observa herniación de la totalidad del estómago hacia el tórax. En el parénquima pulmonar se observa atelectasia compresiva en el parénquima pulmonar adyacente a la hernia.

Impresión:
Examen negativo para disección aórtica. Leve cardiomegalia. Gran hernia hiatal con la totalidad del estomago a nivel intratorácico.